TC de tórax

Hallazgos:
El árbol traqueo bronquial principal permeable. Persiste un similar número de nódulos pulmonares que en estudio previo, de los cuales aquel ubicado en el segmento posterior del lóbulo superior derecho mide en la actualidad 2 cm, del segmento superior del lóbulo inferior derecho mide 11 mm. Nódulo parahiliar izquierdo 10 mm. No se observa aparición de nuevos nódulos. En el mediastino no hay adenopatías. Los grandes vasos mediastínicos son de calibre normal. Corazón de tamaño normal, sin derrame pericárdico. Ha aparecido derrame pleural de leve cuantía mayor a derecha. No se observa realce de las hojas pleurales. El hemidiafragma derecho se observa elevado y hay atelectasia pasiva de los segmentos basales del lóbulo inferior derecho. Banda atelectásica en el lóbulo inferior izquierdo. No observo lesiones óseas.

Impresión:
Control de enfermedad neoplásica diseminada, el nódulo de mayor tamaño (lóbulo superior derecho) ha disminuido su volumen respecto al estudio previo y el resto permanece estable. Ha aparecido derrame pleural bilateral.